Tomografía computada de tórax

Hallazgos:
Insuflación pulmonar adecuada. No se observa foco de condensación. No se observa derrame pleural. Cámara cardíaca de tamaño normal. Leve dilatación del tronco de la arteria pulmonar (3.1 cm.). No se observa linfonodos mediastínicos aumentados de tamaño. No se observa derrame pleural. Pequeño nódulo poligonal de 3.5 mm. de diámetro en el segmento basal posterior del lóbulo inferior izquierdo posiblemente linfonodo intrapulmonar por su forma. Nódulo de 4.5 mm. de diámetro en el segmento lingular superior.

Impresión diagnóstica:
Discreta dilatación del tronco de la arteria pulmonar ¿hipertensión pulmonar?. Nódulos pulmonares de naturaleza indeterminada. El del lóbulo inferior izquierdo, por su tamaño y forma poligonal, posiblemente corresponda linfonodo intrapulmonar.